TC de tórax
Descripción de hallazgos: Tráquea y bronquios principales permeables. Las bronquiectasias cilíndricas basales bilaterales. Opacidades reticulares finas periféricas, subpleurales, difusas y de predominio basal anterior. Se asocia a algunas bronquiectasias por tracción y un área de panal aislado en el lóbulo medio. 9 línea focos de relleno alveolar periférico en el segmento lateral del lóbulo medio, rodeados tenue halo de vidrio esmerilado y que se apoya sobre la superficie pleural. Sus contornos son parcialmente delimitados y se encuentra adyacente al área de fibrosis previamente descrito. Sin derrame pleural ni neumotórax. Linfonodo paratraqueal izquierdo levemente aumentado tamaño, mide 11 mm. Grandes vasos mediastínicos de trayecto y calibre normal. Presenta variante anatómica en las ramas del arco aórtico, con un tronco común para la arteria carótida izquierda y el tronco braquiocefálico. Corazón de tamaño normal. Ateromatosis con placas calcificadas en aorta, vasos supraaórticos y coronarios. Cambios degenerativos en columna vertebral. Lóbulo tiroídeo izquierdo aumentado de tamaño por nódulo levemente hipodenso con pequeña calcificación, que mide 25 mm. Hígado de forma, tamaño y densidad normal. Presenta múltiples lesiones de aspecto quístico en lóbulo hepático derecho, que mide 67 x 71 mm.
Impresión diagnóstica: Bronquiectasias cilíndricas basales bilaterales. Hallazgos de enfermedad pulmonar intersticial inicial con escasos elementos de fibrosis. Foco de relleno alveolar en segmento lateral del lóbulo medio de naturaleza indeterminada. Podría ser de origen inflamatorio. Se sugiere controlar en 6 - 8 semanas. Ateromatosis aortocoronaria. Nódulo tiroideo izquierdo.